ANTECEDENTES CLÍNICOS: Obs tromboembolismo pulmonar. Sarcoma de muslo metastásico.
HALLAZGOS: En el territorio vascular pulmonar no se observan defectos de llene que sugieran trombos. El tronco de la arteria pulmonar de calibre normal, mide 20 mm. Corazón de tamaño normal. La relación VD - VI menor de 1. Aorta torácica trayecto y calibre conservado. Gran masa del hemitórax izquierdo con signos de erosión cortical de la segunda costilla izquierda. La masa se proyecta al tejido adiposo de la pared torácica en la región superior, sin sobrepasar el plano muscular, y también invade el tejido adiposo mediastínico. Nódulos pulmonares grandes bilaterales compatibles con metástasis, conocidas. Engrosamiento intersticial basal izquierdo. Leve derrame pleural izquierdo.
IMPRESIÓN: Examen sin hallazgos sugerentes de tromboembolismo pulmonar.